Informe de TC de tórax
Hallazgos: Tráquea y bronquios principales de calibre conservado y permeable. Grandes vasos permeables y de calibre conservado. Pulmones adecuadamente insuflados. A nivel del lóbulo medio se observa una condensación con múltiples áreas cavitadas de hasta 26mm y algunas bronquiectasias por tracción. Se observan dos nódulos pulmonares, uno en vidrio esmerilado de 5 mm en el segmento posterior del lóbulo superior derecho y otro de 7 mm paraseptal en segmento apical del lóbulo inferior derecho. Derrame pleural derecho moderado, con algunos bordes convexos y una disposición antigravitatorio asociado a leve engrosamiento pleural con realce con el medio de contraste. Atelectasias subsegmentarias basales derechas. Corazón de tamaño conservado. No se observan linfonodos mediastínicos mayores a 10 mm. Incidentalmente se observa un aumento del volumen tiroideo.
Impresión: Condensación del lóbulo medio asociado a cavitaciones. Derrame pleural derecho moderado, tabicado y con signos tomográficos de empiema. Nódulos pulmonares de naturaleza indeterminada. Aumento del tamaño tiroideo, que se sugiere evaluar con ecografía.